TOMOGRAFÍA COMPUTADA DE TÓRAX

HALLAZGOS:
Examen técnicamente de adecuado, con adecuada opacidad de tronco arterial pulmonar y de ramas. No se observa defectos de llene en arteria pulmonar y sus ramas sugerentes de trombos. Defecto de llene parcial de vena innominada de 9 x 3 mm, sin cambios. El tronco de la arteria pulmonar que es de calibre normal, mide 27 mm. Resto examen sin cambios.

IMPRESIÓN:
Trombosis aguda no oclusiva en vena innominada. Sin evidencia de tromboembolismo pulmonar.